TC de tórax
Descripción de hallazgos: Vía aérea principal permeable. Opacidades en vidrio esmerilado bilaterales, de predominio central y peribroncovascular, asociado a algunos focos de relleno alveolar en los lóbulos inferiores, principalmente en sus segmentos superiores. Se identifican algunas zonas hiperventiladas con patrón en mosaico. Engrosamiento septal y bandas atelectásicas bilaterales. No se identifica nódulos sospechosos. Pequeño nódulo sólido intracisural de 3 mm (imagen 143), compatible con linfonodo. No se observa derrame pleural. Corazón de tamaño normal. No se identifica derrame pericárdico. Grandes vasos mediastínicos permeables, de calibre normal. No se identifica linfonodos mediastínicos mayores de 10 mm. No se observa lesiones óseas traumáticas ni destructivas.
Impresión diagnóstica: Compatible con enfermedad pulmonar difusa con patrón no UIP . En el contexto clìnico adecuado considerar infección pulmonar por agente oportunista. Considerar en el diagnóstico diferencial neumonitis por hipersensibilidad dentro de otras opciones.